Antecedentes: Osteosarcoma extremidades. Evaluar respuesta a tratamiento. Se compara con examen de mayo de 2018.
Hallazgos: Vía aérea principal permeable. No se observa focos de condensación. En lugar del nódulo pulmonar sólido del segmento basal lateral del lóbulo inferior derecho actualmente se observa una imagen quística de 9 mm de pared fina, bien definida, sin alteración del parénquima circundante. No se observa nódulos pulmonares ni derrame pleural. Grandes vasos mediastínicos permeables y de calibre normal. Corazón de tamaño normal. No se observa adenopatías. Reservorio de quimioterapia en región pectoral derecha, con extremo distal de catéter en vena cava superior. Esqueleto torácico sin lesiones destructivas.
Impresión diagnóstica: Quiste pulmonar del lóbulo inferior derecho en relación a nódulo descrito en examen previo, posiblemente reflejando respuesta a quimioterapia.